Hallazgos:
En el lóbulo inferior derecho, se observa una masa central de aspecto neoplásico que mide 5,8 x 5,3 cm, que rodea los bronquios para el lóbulo inferior, obliterando los bronquios para los segmentos anterior y lateral. Estos segmentos se observan atelectásicos y con broncograma mucoso. En la periferia de lóbulo inferior, en el segmento superior se observa otra masa que mide 3,4 cm que contacta ampliamente con la superficie pleural. La masa central descrita se extiende rodeando también el bronquio intermediario y parte del bronquio por el lóbulo medio. En el resto del parénquima pulmonar destaca moderado enfisema paraseptal y centro lobulillar. El mediastino se observa una gran masa subcarinal de 7,6 x 6,3 cm que se continúa con la masa descrita en la región hiliar y que tiene el aspecto de un conglomerado de adenopatías metastásicas. Esta también se continua con una masa paratraqueal que mide 5,3 x 6,4 cm aproximadamente que también corresponde a un conglomerado de adenopatías. La vena cava superior se encuentra inmediatamente adyacente a masa descrita previamente y se observan disminuida de calibre, pero sin evidencias de trombosis. Leve derrame pleural derecho. Grandes vasos de calibre normal. Ateromatosis aórtica. Corazón de tamaño conservado. En las regiones visibles del abdomen se observan dos masas suprarrenales, una cada lado, de 4,2 y 3,4 cm de diámetro mayor, la derecha e izquierda respectivamente No se observan lesiones óseas.

Impresión:
Masas de aspecto neoplásico en el lóbulo inferior derecho asociado a atelectasia de parte del lóbulo inferior secundario a obstrucción bronquial. Invasión hiliar derecha y del mediastino con conglomerado de adenopatías metastásicas principalmente ubicadas en la región paratraqueal y subcarinal. Leve derrame pleural derecho. Nódulos suprarrenales bilaterales compatibles con implantes secundarios. Enfisema pulmonar. Ateromatosis aórtica.